TC de tórax
Hallazgos: Árbol tráqueo bronquial principal permeable. Grandes vasos mediastínicos de trayecto y calibre normal. Ateromatosis de aorta abdominal. Pulmones adecuadamente insuflados sin imágenes de condensación. Enfisema paraseptal y centro lobulillar de predominio en lóbulos superiores. Hacia las bases se suma reticulo intralobulillar con bronquiolectasias y vidrio esmerilado. Nódulo en poligonal en el segmento lateral del lóbulo inferior izquierdo de 8 mm. No se observa otros linfonodos mayores de 3 mm. No se observan linfonodos mediastínicos aumentados de tamaño. No se observa derrame pleural ni neumotórax. Corazón de tamaño normal. No se observa derrame pericárdico.
Impresión diagnóstica: Examen sin hallazgos de diseminación intra torácica. Enfisema para septal y centro lobulillar, asociado a fibrosis cortical y vidrio esmerilado, todo esto posiblemente relacionado a hábito tabáquico. Nódulo pulmonar en el segmento lateral del lóbulo inferior izquierdo de características benignas. Ateromatosis aórticas.